Informe de TC de tórax
Hallazgos: Árbol tráqueo bronquial principal permeable. Pulmones adecuadamente insuflados, sin imágenes de condensación. Persisten los pequeños nódulos pulmonares bilaterales, sin cambios. Enfisema paraseptal y centrolobulillar bilateral de predominio basal izquierdo, sin cambios significativos. No se observa derrame pleural ni pericárdico. Grandes vasos mediastinicos sin alteraciones. Algunas placas de ateroma calcificadas aorto-coronarias y de ramas supraaórticas. Reservorio de quimioterpia en hemitórax superior izquierdo con catéter subclavio ipsilateral con extremo distal en vena cava superior. Corazón de tamaño normal. No se observan linfonodos mediastínicos aumentados de tamaño. Cambios postquirúrgicos de esófago distal.
Impresión: Nódulos pulmonares bilaterales estables. Enfisema pulmonar. Ateromatosis calcificada aórtica y coronaria.